Informe de TC de tórax

Hallazgos:
Tráquea y bronquios principales permeables. Dos nódulos en segmento anterior del lóbulo superior derecho, de 3 y 4.5 mm. Nódulo de 3 mm en segmento basal lateral del lóbulo inferior derecho. Nódulo menor a 2 mm en el plano cisural menor a derecha. No se observa áreas de condensación ni signos de enfermedad pulmonar intersticial. No se observa derrame pleural. En el mediastino no hay evidentes adenopatías. Aorta y arteria pulmonar de calibre normal. Corazón de tamaño normal, sin alteraciones pericárdicas.

Impresión diagnóstica:
Cuatro nódulos pulmonares de aspecto tomográfico indeterminado.